Tomografía computada de tórax

Descripción de hallazgos:
Árbol traqueobronquial principal permeable. Pulmones adecuadamente insuflados, sin imágenes de condensación ni nódulos sospechosos. Nódulos sólidos poligonales de 4 mm en segmento anterior del LSD (serie 1 imagen 154) y de 3 mm en segmento lateral del LM (serie 1 imagen 221), con aspecto de linfonodos intrapulmonares. Tenue opacidad parcheada en vidrio esmerilado en la periferia del segmento anterior del lóbulo superior izquierdo que persiste en adquisición en prono (serie 1 imagen 155). Finas bandas atelectásicas laterales. Vidrio esmerilado en el aspecto posterior de lóbulos inferiores, de aspecto hipoventilatorio. No se observa derrame pleural ni pericárdico. Corazón de tamaño normal. Grandes vasos mediastínicos de calibre normal. No se observan linfonodos mediastínicos aumentados de tamaño. Esqueleto torácico sin lesiones de aspecto agresivo.

Impresión:
Sin evidencia de diseminación torácica. Pequeña opacidad en vidrio esmerilado aislada superior izquierda, de aspecto inflamatorio - infeccioso.